Tomografía computada de tórax
Hallazgos: Árbol tráqueo-bronquial principal permeable. Grandes vasos mediastínicos de trayecto y calibre normal. Calcificaciones parietales aorticas. Pulmones bien insuflados, no se observa derrame pleural. Aumento de partes blandas costales que impronta hacia la pleura en los segmentos anterior del LSD y segmento ápico posterior del LSI. Nódulo de 3 mm en segmento lateral del lóbulo medio. Banda de aspecto cicatricial en ápex del LSD Pequeña área de opacidad de base pleural en segmento superior LID, Atelectasias sub segmentarias en segmentos basales posteriores de aspecto secuelar. No se observa linfonodos mediastínicos aumentados de tamaño. Pequeña adenopatía paravertebral izquierda. Lesión quística de densidad liquida en región epicardica derecha de 35 mm. Corazón de tamaño normal. Múltiples lesiones escleróticas costales, vertebrales y esternales asociada a aumento de partes blandas concordante con patología de base. Incidentalmente se identifica fractura escapular derecha.
Impresión: Examen sin hallazgos sugerentes de contusión pulmonar. Nódulo pulmonar en segmento descrito. Extenso compromiso esquelético concordante con enfermedad de base. Fractura escapular derecha.